TC de tórax

Hallazgos:
Vía aérea principal permeable. Pequeño traqueocele posterolateral derecho, sin signos de complicación. No se observan focos de condensación ni nódulos sospechosos. Nódulo poligonal en segmento lateral del lóbulo inferior izquierdo de 5 mm, con aspecto de linfonodo intra pulmonar. Quiste aéreo aislado en segmento superior del lóbulo inferior derecho de 9 mm, inespecífico. Discretas densidades en vidrio esmerilado lingulares inferiores y en el segmento basal anteromedial del lóbulo inferior izquierdo inespecíficas y probablemente hipoventilatorias. No se identifica derrame pleural. Pericardio fino, sin derrame. Corazón de tamaño normal. Grandes vasos mediastínicos de calibre normal. Adenopatías axilares bilaterales de hasta 16 mm a izquierda y otras más pequeñas retropectorales de hasta 10 mm y retrocrural derecha de 7 mm. Linfonodos cervicales inferiores visualizados de hasta 11 mm. No se identifican lesiones óseas de aspecto agresivo en esqueleto torácico. Tiroides de tamaño normal. Algunos linfonodos retroperitoneales visibles como los interaortocavas también aumentados de tamaño, miden hasta 10 mm. Litiasis de 3 mm en el tercio medio del riñón derecho, no obstructiva. Bazo no visualizado.

Impresión diagnóstica:
Adenopatías axilares bilaterales y otras más pequeñas retropectorales, retroperitoneales y cervicales inferiores bilaterales, de naturaleza indeterminada. Nefrolitiasis derecha no obstructiva.